Tomografía computada de tórax

Descripción de hallazgos:
Árbol traqueo bronquial principal permeable. No se observa imágenes de condensación. Signos de enfermedad pulmonar intersticial difusa, caracterizada por patrón reticular de predominio periférico, con gradiente apico basal, asociado a escasas bronquiectasias y bronquiolectasias por tracción. Presenta opacidades con atenuación en vidrio esmerilado bilaterales en esta misma zona, de predominio periférico y basal, similar a los estudios previos. Moderado enfisema paraseptal y centrolobulillar, sin cambios significativos. No han variado significativamente de tamaño los múltiples nódulos sólidos bilaterales. El mayor de ellos, subpleural, se ubica en el segmento basal lateral del lóbulo inferior derecho, mide 11 mm (imagen 208), sin cambios. No se observa derrame pleural ni pericárdico Corazón de tamaño normal. Grandes vasos mediastínicos de calibre y trayecto conservado. Placa ateromatosa calcificada aórtica aislada. Persisten las adenopatías mediastínicas a nivel paratraqueal superior derecho, subaórticos e hiliares. La mayor de ellas mide 15 mm. Pequeña hernia hiatal. Esqueleto torácico sin lesiones traumáticas ni infiltrativas evidentes. Hígado con disminución de su densidad en forma difusa.

Impresión diagnóstica:
Múltiples nódulos pulmonares bilaterales, de naturaleza indeterminada, sin cambios desde el año 2015. Enfisema pulmonar moderado Enfermedad pulmonar intersticial con algunos elementos de fibrosis, sin cambios significativos. Plantea el diagnóstico de una enfermedad intersticial asociada al tabaco. Adenopatías mediastínicas e hiliares sin variación significativa de tamaño en los controles, no específicas. Ateromatosis aórtica.